Tomografía computada de tórax
Hallazgos: Árbol traqueobronquial principal permeable. Vía aérea principal permeable. Persiste sin cambios el foco de condensación - atelectasia alargado periférico peribroncovascular en el segmento apicoposterior del lóbulo superior izquierdo. Atelectasias en el lóbulo inferior izquierdo y língula asociadas a cambios postquirúrgicos basales. No se han agregado nódulos pulmonares. No se observa derrame pleural. Pericardio fino, sin alteraciones. Corazón de tamaño normal. Calcificaciones en arterias coronarias. Grandes vasos mediastínicos permeables y de calibre conservado. Placas ateromatosas mixtas aórticas y placa hipodensa en el origen de la arteria subclavia izquierda, sin estenosis significativa. Linfonodos mediastínicos de tamaño normal. No se observa lesiones óseas destructivas. Cambios degenerativos en columna vertebral.
Impresión diagnóstica: Estudio sin evidencia de diseminación al tórax de primario conocido. Pequeño foco de condensación persistente del lóbulo superior izquierdo, sin cambios. Ateromatosis aortocoronaria.